INFORME DE TC DE TÓRAX
HALLAZGOS: Vía aérea central permeable. Persiste el foco de condensación con base pleural en segmento basal posterior del LID y se ha hecho evidente otro más pequeño hacia lateral, compatibles con infartos. Bandas atelectásicas bibasales. No se observa nódulos sospechosos. Superficies pleurales y pericardio sin alteraciones. Corazón de tamaño normal, relación VD/VI < a 1. Ateromatosis aortocoronaria. Persiste el defecto de llene de la rama de la arteria pulmonar para el segmento basal posterior del LID, compatible trombo. Grande vasos mediastínicos de calibre normal. Tronco de la arteria pulmonar mide 23 mm. No se observa adenopatías mediastínicas. Múltiples lesiones osteolíticas y otras mixtas, que comprometen cuerpos vertebrales, esternón y arcos costales. Fractura patológica de la plataforma inferior de T11, estable desde abril.
IMPRESIÓN DIAGNÓSTICA: Tromboembolismo pulmonar subagudo-crónico basal posterior del LID, con desarrollo de pequeño infarto pulmonar adyacente al ya visualizado previamente. Múltiples metástasis óseas con fractura patológica de la plataforma inferior de T11 estable. Resto sin variaciones significativas que consignar.